TC de tórax
Hallazgos: Árbol traqueo-bronquial principal permeable. Enfermedad pulmonar difusa caracterizada por reticulo intralobulillar y vidrio esmerilado, con elementos de fibrosis (bronquiolectasias por tracción y panal). En el eje craneo caudal se observa predominio basal de las alteraciones. En el eje axial se observa compromiso periférico y peribroncovascular. Como hallazgos asociados destaca la presencia de lobulillos de mayor transparencia y densidades centrolobulillares. Tenues engrosamientos pleurales en ápices pulmonares. Corazón de tamaño normal. Grandes vasos mediastínicos de trayecto y calibre normales, con placas calcicas parietales en arco aórtico y vasos supra aórticos. Linfonodos mediastínicos menores de 10 mm de diámetro en el eje menor.
Impresión diagnóstica: Enfermedad pulmonar difusa con elementos de fibrosis con patrón compatible con UIP. La presencia de lobulillos de mayor transparencia y la distribución peribroncovascular hacen plantear la posibilidad de neumonitis por hipersensibilidad o enfermedad del tejido conectivo.